HALLAZGOS:
Árbol traqueo-bronquial principal permeable. No se observa imágenes de condensación. Leve aumento de tamaño del nódulo pulmonar basal derecho, que actualmente mide 10 mm (antes medía 8 mm). El resto de los pequeños nódulos e imágenes cavitadas en control se mantienen estables respecto estudio previo. No han aparecido otros nódulos mayores a 5 mm. Corazón de tamaño normal. Grandes vasos mediastínicos de trayecto y calibre normales. No se observan linfonodos mediastínicos aumentados de tamaño. No se visualizan lesiones óseas destructivas. Espondilosis dorsal. Pectus excavatum, con índice de Haller de 3,1, medido a nivel de la apófisis xifoides. Esclerosis del cuerpo vertebral T4, sin cambios. Reservorio de quimioterapia en pared torácica derecha, con catéter con su extremo distal en vena cava superior. Nódulo tiroideo derecho de centro hipodenso de 20 mm, sin cambios significativos.

IMPRESIÓN DIAGNÓSTICA:
Discreto aumento de tamaño del nódulo basal derecho. Resto los pequeños nódulos en control se mantienen estables. Resto del estudio sin cambios.